INFORME DE TC DE TÓRAX
ANTECEDENTES: Estudio preoperatorio revascularización miocárdica.
HALLAZGOS: Árbol traqueobronquial principal permeable. Pequeño divertículo traqueal derecho de 4 mm. Engrosamiento bronquial. No se identifica focos de condensación ni nódulos sospechosos. Pequeño nódulo de 3 mm en el segmento apicoposterior del lóbulo superior izquierdo (imagen 27). No se identifica derrame pleural. Grandes vasos mediastínicos de calibre y trayecto normales, con algunas calcificaciones en el arco aórtico y aorta descendente. No se observa placas calcificadas en la raíz aórtica ni en la aorta ascendente. No se identifican adenopatías mediastínicas ni hiliares. Corazón levemente aumentado de tamaño a expensas del VI. Calcificaciones en el tronco izquierdo, rama circunfleja y DA. Leve cantidad de líquido pericárdico. El estudio con ventana ósea no muestra lesiones traumáticas ni destructivas torácicas. Nódulos hepáticos hipodensos de aspecto quístico. Dilatación de la aorta infrarrenal hasta 46 mm, parcialmente evaluable en esta adquisición. Nódulo exofítico renal derecho, que también puede corresponder a quiste.
IMPRESIÓN: Ateromatosis aortocoronaria. Cardiomegalia leve. Aneurisma de la aorta infrarrenal.